Hallazgos:
Árbol traqueo-bronquial principal permeable. Nódulos pulmonares sólidos visualizados en estudio previo se encuentran de similar tamaño y morfología. No han aparecido nuevos nódulos pulmonares. Moderado enfisema paraseptal y centrolobulillar, con bulas subpleurales biapicales, sin cambios. No se visualizan imágenes de condensación. Material de sutura radiopaco en el segmento apicoposterior del lóbulo superior izquierdo Superficies pleurales y pericardio sin alteraciones. Corazón de tamaño normal. Ateromatosis cálcica coronaria. Grandes vasos mediastínicos de trayecto y calibre normales. Ateromatosis cálcica aórtica. No se observan linfonodos mediastínicos aumentados de tamaño. No se observan lesiones óseas. Espondilosis dorsal. Reservorio de quimioterapia en pared torácica anterior derecha, con extremo distal del catéter en vena cava superior.

Impresión:
Múltiples nódulos pulmonares derechos, sin cambios significativos respecto a estudio previo. Moderado enfisema pulmonar mixto. Ateromatosis aórtica y coronaria.